Descripción de hallazgos:
El nódulo del lóbulo superior derecho de 1,6 cm, el nódulo del segmento superior del lóbulo inferior derecho de 1 cm y el nódulo del lóbulo superior izquierdo, de 0.9 cm, no presentan variaciones significativas. El resto de los pequeños nódulos pulmonares, en su mayoría menores de 5 mm de diámetro tampco presentan variaciones significativas. No han aparecido nuevos nódulos pulmonares. Las estructuras vasculares mediastínicas no presentan alteraciones. No se observa linfonodos mediastínicos aumentados de tamaño. Escasas placas calcificadas en las paredes aórticas. Cámaras cardiacas de tamaño normal.